Hallazgos:
Tráquea y bronquios principales permeables, secreciones traqueales. Atelectasia parcial de lóbulos inferiores, observándose a derecha foco hipodenso periférico en el segmento basal lateral. Densidades centrolobulillares aisladas en el segmento posterior del lóbulo superior derecho, en el segmento superior del lóbulo inferior derecho y en el segmento superior del lóbulo inferior izquierdo. Leve enfisema pulmonar paraseptal. Nódulo sólido de 3 mm del segmento apical del lóbulo superior derecho. Leve derrame pleural bilateral. Corazón de tamaño normal. Calcificaciones coronarias y de los planos valvulares mitral y aórtico. Pericardio fino. Grandes vasos mediastínicos de trayecto y calibre normal. Ateromatosis aórtica. Catéteres venosos yugular derecho y de inserción periférica derecho con extremo en vena cava superior. Esqueleto tóracico sin lesiones traumáticas ni destructivas. Tiroides aumentada de tamaño a expensas de un gran nódulo derecho heterogéneo de aproximadamente 37 mm, que desplaza la tráquea. Ginecomastia bilateral. Sonda enteral avanzada a estómago.

Impresión diagnóstica:
Atelectasia parcial de lóbulos inferiores. Foco hipodenso periférico intraatelectásico del lóbulo inferior derecho, que puede ser de origen inflamatorio o isquémico. Nodulillos centrolobulillares bilaterales de aspecto inflamatorio. Leve derrame pleural bilateral. Ateromatosis aortocoronaria. Nódulo tiroideo derecho. Enfisema pulmonar.